Tomografía computada de tórax

Hallazgos:
Árbol traqueo-bronquial principal permeable. No se observa focos de condensación ni nódulos mayores de 3 mm No se observan nódulos sospechosos. No se observan engrosamiento ni derrame pleural. Tampoco hay signos de neumotórax. Corazón de tamaño normal. Mínimo derrame pericárdico. Grandes vasos mediastínicos de trayecto y calibre conservados. Ateromatosis calcificada coronaria. No se identifican adenopatías hiliares ni mediastínicas. Tiroides aumentada levemente de volumen. Esqueleto torácico sin evidencia lesión ósea traumática ni destructiva.

Impresión:
Mínimo derrame pericárdico. Ateromatosis calcificada coronaria.